Hallazgos: Árbol traqueo-bronquial principal permeable. Bronquiectasias de aspecto quístico y algunas varicosas en língula y lóbulo inferior izquierdo, con mayor compromiso del segmento basal anteromedial. Se asocia disminución de volumen y engrosamiento de los bronquios. Además la vía aérea distal de los segmentos basales del lóbulo inferior izquierdo muestran imágenes de impactación mucosa y algunas opacidades centrolobulillares peribronquiales. No se observan focos de condensación. Nódulos calcificados benignos en pulmón derecho de hasta 4 mm. Superficies pleurales sin alteraciones, sin derrame. Discreto engrosamiento del pericardio, con espesor de 3mm. Corazón de tamaño normal. Grandes vasos mediastínicos de trayecto y calibre conservados. No se observan adenopatías mediastínicas. Linfonodo axilar derecho algo prominente, mide 10 x 17 mm en sus dos ejes axiales mayores, inespecífico. Esqueleto torácico sin lesiones traumáticas ni infiltrativas evidentes.
Impresión: Bronquiectasias en língula y lóbulo inferior izquierdo, asociado a compromiso inflamatorio de la vía aérea distal. Discreto engrosamiento del pericardio, hallazgo acorde con diagnóstico de referencia.